Informe de TC de tórax
Descripción de hallazgos: No se observan defectos de llene en el territorio vascular pulmonar que sugieran tromboembolismo. El tronco de la arteria pulmonar principal mide 34 mm. Corazón aumentado de tamaño. La relación ventrículo derecho-ventrículo izquierdo es menor de uno. Leve derrame pericárdico laminar. Pulmones hipoinsuflados con bandas atelectásicas basales bilaterales. No se observan focos de condensación ni nódulos. Leve derrame pleural bilateral. Linfonodos mediastínicos sin alteraciones.
Impresión: Sin hallazgos de tromboembolismo pulmonar. Cardiomegalia. Aumento de calibre del tronco de la arteria pulmonar. Leve derrame pleural. Derrame pericárdico laminar.